TC de tórax

Hallazgos:
Tubo traqueal 4 cm de la carina. CVC en vena cava superior. Sonda enteral en cavidad abdominal. Árbol tráqueo-bronquial principal permeable. Escasas secreciones en la traquea y bronquios principales bilateral. Grandes vasos mediastínicos de trayecto y calibre normal. Pulmones bien insuflados. En el segmento apical del lóbulo superior y en el segmento posterior, ambas a nivel subpleural, del hemitorax derecho, se observan pequeños dos focos de condensación. Opacidades hipoventilatorias basales izquierdas. No se observan evidentes signos de tromboembolismo. No se observa derrame pleural. Linfonodos mediastínicos de tamaño normal Corazón de tamaño limite superior.

Impresión:
Pequeños focos de condensación aislados en el LSD inespecíficos.